Tomografía computada de tórax

Hallazgos:
Artefactos de movimiento. Pulmones hipoinsuflados. Árbol tráqueo-bronquial principal permeable. Grandes vasos mediastínicos de trayecto y calibre normal. Focos de condensación en ambos lóbulos inferiores, de mayor tamaño a izquierda de aspecto atelectásico. Atelectasia subsegmentaria en lóbulo superior derecho. Leve derrame pleural bilateral. No se observa linfonodos mediastínicos aumentados de tamaño. Corazón de tamaño normal. Sonda enteral intraesofágica avanzada hasta estómago.

Impresión:
Focos de condensación bilaterales de aspecto atelectásico. Derrame pleural bilateral laminar.